Informe de TC de tórax
Hallazgos: El origen de las arterias coronarias es normal. El score de calcio coronario es de 0 UA, es decir, sin calcificaciones coronarias medibles. Corazón de tamaño normal, no se observa derrame pericárdico. Tronco de la arteria pulmonar y raíz aórtica de calibre normal. Pequeñas calcificaciones parietales en el arco aórtico. Hernia hiatal por deslizamiento. Vía aérea principal permeable. Pulmones sin imágenes de condensación ni nódulos de aspecto sospechoso. No se observa derrame pleural. Sin lesiones óseas de carácter agresivo.
Impresión: Score de calcio coronario de 0 UA. Mínima ateromatosis aórtica. Hernia hiatal.